Tomografía computada de tórax

Hallazgos:
Árbol traqueobronquial principal permeable. Nódulo sólido calcificado de 11 mm adosado a la cisura mayor derecha, benigno. Nódulo sólido de 3 mm en el segmento anterior del LSI, (imagen 63). Patrón de atenuación en mosaico de predominio hacia las bases, sin disminución del calibre de los vasos en las áreas de menor atenuación y sin aumento en espiración. Tenue retículo en el aspecto posterior de lóbulos inferiores, que no desaparecen en prono, pudiendo corresponder a patología inflamatoria o cambios fibróticos. Atelectasias subsegmentarias en língula, LM y LII. Atelectasia parcial cicatricial en el LM. Placa pleural calcificada de 19 mm en relación al segmento basal lateral del LID. No se observa derrame pleural. Pericardio sin alteraciones. Corazón de tamaño normal. Grandes vasos mediastínicos de calibre y trayecto normales. Ateromatosis cálcica aórtica y de vasos supra aórticos. Algunos linfonodos mediastínicos calcificados, de tamaño normal. No se observan lesiones óseas traumáticas ni destructivas en el esqueleto toráxico. Tiroidectomizada.

Impresión diagnóstica:
Leve vidrio esmerilado bilateral inespecifico. Nódulo calcificado adosado a la cisura mayor derecha, benigno. Placa pleural calcificada aislada a derecha de aspecto secuelar. Ateromatosis cálcica aórtica y de vasos supra aórticos. Linfonodos mediastínicos calcificados.